TC de tórax

Hallazgos:
Catéter venoso subclavio izquierdo en extremo distal en vena braquiocefálica ipsilateral. Arbol traqueobronquial principal permeable, con algunas secreciones a nivel de tráquea. Se observan múltiples pequeñas opacidades lobulillares en vidrio esmerilado, de predominio en lóbulos superiores, asociado a engrosamiento intersticial interlobulillar. Nódulo de 6 mm en segmento medial del lóbulo medio. Nódulo de 2 mm en segmento basal posterior del lóbulo inferior derecho. Nódulo de 7 mm en el segmento ápico-posterior del lóbulo superior izquierdo. Gran derrame pleural a izquierda y leve a derecha asociado a atelectasia del pulmón subyacente. Se observan múltiples adenopatías supraclaviculares, paratraqueales superiores derechas, periaórticas, en ventana aortopulmonar, paratraqueales inferiores, hiliares, subcarinales y paracardíacas derechas, al igual que a nivel axilar la mayor de 4 cm localizada a nivel subcarinal. Grandes vasos mediastínicos de calibre conservado. Corazón de tamaño conservado.

Impresión diagnóstica:
Múltiples adenopatías cervicales, mediastínicas, hiliares y axilares, compatible con síndrome linfoproliferativo. Moderado derrame pleural a izquierda y leve a derecha asociado a atelectasias del pulmón subyacente. Las alteraciones descritas en parénquima pulmonar pudieran corresponder a compromiso secundario de enfermedad de base. En el diagnostico diferencial de los septos interlobulillares engrosados se debe incluir la posibilidad de congestión pulmonar. Las opacidades lobulillares pueden guardar relación con un cuadro infeccioso agregado.